Hallazgos:
Examen técnicamente adecuado, con buena opacificación de la arteria pulmonar y sus ramas. No se observan defectos de llene en el árbol arterial pulmonar compatibles con trombos. Tronco de la arteria pulmonar de 23 mm de diámetro. Cámaras cardiacas de tamaño conservado, con relación VD/VI < 1. Árbol traqueo-bronquial principal permeable. Las opacidades en vidrio esmerilado han aumentado significativamente en número y en densidad en este examen, observándose múltiples nódulos y nodulillos centrolobulillares, algunos de ellos confluentes hasta formar focos de condensación y en algunas zonas marginados por áreas de atenuación en vidrio esmerilado. Se ha hecho más extenso el foco de relleno alveolar periférico del segmento basal posterior del lóbulo inferior izquierdo. No se observa neumotórax ni derrame pleural. Corazón de tamaño normal. No se observa derrame pericárdico. Grandes vasos mediastínicos sin alteraciones. Catéter central derecho con extremo distal en unión cavoatrial. Resto sin cambios significativos.

Impresión:
Examen sin evidencias de tromboembolismo pulmonar. Múltiples nódulos centrolobulillares bilaterales y foco de condensación basal izquierdo, de mayor extensión, que impresionan en contexto inflamatorio - infeccioso.